Tomografía computada de tórax
Hallazgos: Pulmones adecuadamente insuflados. Bandas atelectásicas en ambos lóbulos inferiores. Nódulos en segmento anterior de lobulo superior derecho y lobulo medio se mantienen de similares características con respecto a examen previo. Se observa dos nódulos pulmonares en el segmento basal lateral del lobulo inferior izquierdo, de 4,2 y 3,4 cm. No se observa derrame pleural ni neumotórax. En control previo existian focos de condensación a ese nivel por lo que no es posible precisar si estos nodulos estaban o no presentes. Arteria pulmonar de calibre normal, mide 2,7 cm. No se identifican defectos de llene sugerentes de trombosis. Silueta cardíaca de tamaño normal. No se observa linfonodos mediastínicos aumentados de tamaños.
Impresión: Nódulos de naturaleza indeterminada derechos, estables en tamaño. Nódulos de naturaleza indeterminada izquierdos, no visualizados en examen previo por las razones mencionadas.